HALLAZGOS:
Árbol traqueo-bronquial principal permeable. No se observa imágenes de condensación. Pequeños nódulos sólidos de 5 mm en el segmento basal posterior del LID (imagen 193), otro el segmento superior de la língula (imagen 128) y otro en segmento basal lateral del LII (imagen 205). No se observa nódulos sospechosos. Superficies pleurales y pericardio sin alteraciones. Corazón de tamaño normal. Grandes vasos mediastínicos de trayecto y calibre normales. No se observa linfonodos mediastínicos aumentados de tamaño. Esqueleto torácico sin lesiones traumáticas ni infiltrativas evidentes.

IMPRESIÓN:
Sin hallazgos de significado patológico específico.